TC de tórax

Descripción de hallazgos:
Aorta torácica de calibre y trayecto normal. La aorta ascendente persiste dilatada en relación a la descendente mide 37 mm y su segmento descendente 19 mm, sin cambios. Persiste el engrosamiento parietal concéntrico difuso que se extiende desde la raíz aórtica hacia aorta abdominal, comprometiendo los troncos supraaórticos predominantemente en carótida común izquierda, sin cambios significativos. No se observan aneurismas, flaps de disección ni hematomas intramurales. Dilatación de arteria bronquial derecha, hasta 4 mm, sin cambios. El tronco de la arteria pulmonar mide 28 mm. Persisten estenosis filiforme de la arteria segmentaria del lóbulo inferior derecho, de similar cuantía. Árbol traqueobronquial principal permeable, con engrosamiento de las paredes de ambos bronquios principales, de menor cuantía respecto a examen previo. Opacidades lineales, basales derechas y del lóbulo medio, de aspecto cicatricial, sin cambios. Ya no se identifica el nódulo del segmento basal lateral del lóbulo inferior izquierdo descrito en examen previo. No se observan otros nódulos. No se observan linfonodos mediastínicos aumentados de tamaño. Corazón de tamaño normal. No se observa derrame pleural ni pericárdico.

Impresión:
Control de arteritis de Takayasu, con compromiso aórtico y supraórtico, estable respecto a examen previo. Disminución significativa del engrosamiento bronquial visualizado en estudios previos. Resto sin cambios significativos.